Antecedentes clínicos: Neutropenia febril, posible foco respiratorio, polipnea.
Hallazgos: Vía aérea principal permeable. Pequeños focos de relleno alveolar periféricos y peribroncovasculares, los de mayor tamaño en el lóbulo superior izquierdo. Esto se acompaña de tenue vidrio esmerilado y opacidades nodulares y micronodulares centrolobulillares difusas, también de predominio superior. Engrosamiento septal liso, mayor en los lóbulos superiores. No se observa derrame pleural. La arteria pulmonar mide 31 mm. Aorta con extensas calcificaciones parietales, así como los troncos supraaórticos. Corazón de tamaño conservado. Extensas calcificaciones en arterias coronarias. No se observa derrame pericárdico. Linfonodos mediastínicos menores de 10 mm. Esqueleto torácico sin lesiones infiltrativas.
Impresión: Los hallazgos descritos en el parénquima pulmonar son sugerentes de compromiso inflamatorio - infeccioso. No es posible descartar infección fúngica. Extensa ateromatosis aortocoronaria. Leve dilatación de la arteria pulmonar.